Informe de TC de tórax

Hallazgos:
Árbol traqueo-bronquial principal permeable. Dilatación bronquial cilíndrica en los segmentos basales de lóbulos inferiores. Opacidades en vidrio esmerilado que compromete LSD y lóbulos inferiores de predominio periférico y subpleural. Imagen nodular sólida ovalada, alargada, distalmente ramificada, de 18 mm x 10 mm con calcificaciones excéntricas asociado a bandas parenquimatosas en segmento posterior izquierdo de LII, que puede corresponder a impactación mucosa en vía aérea dilatada. Calcificaciones en el LII. Nódulo sólido de 5 mm en segmento posterior de LSD (149). Superficies pleurales y pericardio sin alteraciones. Corazón de tamaño normal. Tronco pulmonar mide 23 mm. Grandes vasos mediastínicos de trayecto y calibre normales. No se observan linfonodos mediastínicos aumentados de tamaño. Esqueleto torácico sin lesiones. Dilatación esofágica proximal. Calcificaciones puntiformes hepáticas con aspecto de granulomas.

Impresión diagnóstica:
Focos de vidrio esmerilado parcheado periférico de aspecto inflamatorio con patrón concordante con neumonía COVID. Nódulo en lóbulo inferior izquierdo que puede corresponder a impactación mucosa en vía aérea dilatada. Dilatación esofágica proximal. Se sugiere controlar con TC en 3-6 meses.